Informe de TC de tórax
Hallazgos: Examen técnicamente adecuado, con buena opacificación de la arteria pulmonar y sus ramas. Tronco de la arteria pulmonar de 25 mm de diámetro. Defectos de llene en arterias segmentarias basal lateral derecha y basal posterior izquierda con extensión las ramas subsegmentarias inmediatamente adyacentes, compatibles con trombo. Corazón de tamaño normal. Relacion VD-VI menor a uno. Aorta de calibre normal. Vena cava superior permeable. Árbol tráqueo-bronquial principal permeable. No se identifican condensaciones. Superficies pleurales y pericardio sin alteraciones. No se observa derrame pleural ni neumotorax. Linfonodos mediastínicos de tamaño normal.
Impresión: Tromboembolismo pulmonar bilateral en ramas segmentarias, sin signos de sobrecarga del ventrículo derecho.